Tomografía computada de tórax

Descripción de hallazgos:
Árbol tráqueo bronquial principal permeable. Grandes vasos mediastínicos de trayecto y calibre normales. Placas de ateromas calcificadas en el cayado aórtico. Pulmones bien insuflados, sin focos de condensación. Nódulo de 5 mm en el segmento basal lateral del lóbulo inferior izquierdo, sin variaciones. Algunos nódulos subpleurales bilaterales, el mayor de ellos de 5 mm en el segmento superior del lóbulo inferior izquierdo, sin variaciones respecto a examen previo. No se observa derrame pleural ni neumotórax. Linfonodos mediastínicos de tamaño normal. Corazón de tamaño normal.

Impresión:
Nódulo pulmonar izquierdo de naturaleza indeterminada, estable en tamaño. Nódulos subpleurales bilaterales de aspecto benigno.